Informe de TC de tórax
Hallazgos: Tráquea y bronquios principales permeables, de calibre normal. Tubo traqueal bien posicionado. El compromiso pulmonar bilateral ha disminuido en extensión, migrando a un patrón tipo condensación de distribución peribroncovascular, con discreta dilatación de estructuras bronquiales. Aumento del derrame pleural bilateral. Corazón de tamaño normal. Sin derrame pericárdico. Grandes vasos mediastínicos de trayecto y calibre normal. Menor calibre del tronco de la arteria pulmonar, el que mide aproximadamente 27 mm. Catéteres venosos centrales yugulares derecho e izquierdo, con extremos distales en vena cava superior y unión cavo-atrial, respectivamente. Sonda enteral con extremo distal en antro gástrico.
Impresión: Disminución significativa de la extensión del compromiso pulmonar migrando a un patrón sugerente de neumonía en organización. Aumento del derrame pleural. Disminución de calibre de la arteria pulmonar.